Tomografía computada de tórax
Antecedentes: Cáncer tiroides operado, nódulos pulmonares de hasta 8 mm, se compara con estudio de junio de 2016.
Hallazgos: Árbol traqueo que principal permeable. No se identifica focos de condensación. Múltiples nódulos pulmonares sólidos con distribución al azar bilaterales, la mayoría de mayor tamaño, por ejemplo el nódulo del segmento medial del lóbulo medio que medía 6 mm actualmente mide 9 mm (imagen 152), el nódulo basal medial izquierdo que medía 3 mm actualmente mide 5 mm (imagen 243), un nódulo del segmento basal anterior del lóbulo inferior derecho creció de 7 a 8 mm (imagen 211) y un el nódulo que medía 3 mm del lóbulo medio mide 5 mm (imagen 166). Engrosamiento nodular pleural anterior del lóbulo superior derecho que mide 18 mm (previo 16 mm). Han aparecido al menos tres pequeños focos de engrosamiento pleural nodular a derecha, el mayor de 11 mm en el segmento superior del lóbulo inferior. No se identifica derrame pleural ni pericárdico. Grandes vasos mediastínicos sin alteraciones. Pequeñas adenopatías periesofágicas inferiores, sin cambios significativos. Corazón con aumento de tamaño de las aurículas. No se identifica lesiones óseas traumáticas ni destructivas torácicas.
Impresión: Leve aumento de tamaño de varios nódulos pulmonares bilaterales. Leve aumento de tamaño delengrosamiento pleural anterior derecho y aparición de otros focos de engrosamiento pleural a derecha. Adenopatías periesofágicas sin cambios significativos. Dilatación auricular izquierda.